Tomografía computada de tórax
Hallazgos: Árbol tráqueo-bronquial principal permeable. Grandes vasos mediastínicos de trayecto y calibre normal. Pulmones sin imágenes de condensación. Pequeños nódulos pulmonares de ubicación subpleural en lóbulo inferior derecho (imágenes 196 y 220) de hasta 4 mm. No se observa derrame pleural. No se observa linfonodos mediastínicos aumentados de tamaño. Corazón de tamaño normal. Esqueleto torácico sin lesiones traumáticas ni destructivas. Cambios degenerativos de columna dorsal. Pequeña hernia hiatal por deslizamiento. Imagen nodular en la región medial de la mama izquierda de aproximadamente 12 mm, inespecífica.
Impresión: Pequeños nódulos pulmonares de lóbulo inferior derecho, de naturaleza indeterminada. Pequeña hernia hiatal.